INFORME DE TC DE TÓRAX
DESCRIPCIÓN DE HALLAZGOS: Árbol traqueo-bronquial principal permeable. Nódulo sólido de 5 mm de diámetro en el segmento basal antero-medial del LII (imagen 219). No se observan focos de condensación. Superficies pleurales y pericardio sin alteraciones. Corazón de tamaño normal. Grandes vasos mediastínicos de trayecto y calibre normales. No se observan linfonodos mediastínicos aumentados de tamaño. Esqueleto torácico sin lesiones traumáticas ni infiltrativas evidentes.
IMPRESIÓN DIAGNÓSTICA: Nódulo sólido en el lóbulo inferior izquierdo de carácter inespecífico. Se sugiere control en 6 a 12 meses.